Tomografía computada de tórax
Descripción de hallazgos: Árbol traqueo-bronquial principal permeable. Leve ascenso del hemidiafragma izquierdo. Pulmones sin imágenes de condensación, no se observa nódulos mayores de 5 mm. Vidrio esmerilado y bandas parenquimatosas en la periferia de los segmentos basales anteriores y laterales de los lóbulos inferiores, que persiste en adquisición en prono. Algunos pequeños cambios fibróticos periosteofíticos en la base derecha. Superficies pleurales y pericardio sin alteraciones. Aumento de tamaño de la aurícula izquierda. Grandes vasos mediastínicos de calibre y trayecto normal. El tronco arteria pulmonar es de calibre normal, sin embargo, llama la atención leve dilatación del segmento proximal de las ramas principales pulmonares, especialmente a derecha. Prominencia de arterias bronquiales bilaterales e intercostales izquierdas, hallazgo inespecífico. No se observa linfonodos mediastínicos mayores de 10 mm. No se observa la glándula tiroides. Espondilosis dorsal. Esqueleto torácico sin lesiones traumáticas ni infiltrativas.
Impresión diagnóstica: Escasos cambios fibróticos pulmonares bibasales. Dilatación de aurícula izquierda.